Tomografía computada de tórax

Hallazgos:
Árbol traqueo-bronquial principal permeable. No se observa imágenes de condensación ni nódulos pulmonares mayores de 5 mm. Superficie pleural y pericardio sin alteraciones. Corazón de tamaño normal. Esclerosis cálcica de la válvula aórtica. Grandes vasos mediastínicos de calibre y trayecto conservados. Linfonodos paracardíacos derechos aumentados de tamaño hasta 6 mm. No se identifica otros linfonodos mediastínicos aumentados de tamaño. Esqueleto torácico sin evidencia de lesión traumática ni infiltrativa. Pequeña hernia hiatal por deslizamiento.

Impresión:
Pequeñas adenopatías paracardíacas derechas. Enfermedad cálcica de la válvula aórtica. Hernia hiatal.